Informe de TC de tórax

Hallazgos:
Se obtiene contraste adecuado de la arteria pulmonar y sus ramas arterial y segmentaria. No se observa artefacto de movimiento. El tronco de la arteria pulmonar se observa de calibre normal. Defecto de llene en rama segmentaria basal del lóbulo superior izquierdo asociado a discreto aumento de calibre del vaso afectado. Cámaras cardiacas de tamaño normal. Relación VD - VI menor a 1. No se observa derrame pleural. No se observa derrame pericárdico. Árbol traqueo bronquial principal permeable. Pequeñas placas calcificadas en las paredes aórticas. No se observa linfonodos mediastínicos aumentados de tamaño. No se observa foco de condensación.

Impresión diagnóstica:
Imagen compatible con tromboembolismo pulmonar segmentario sin signos de sobre carga al ventrículo derecho.